TC de tórax

Hallazgos:
Árbol traqueo-bronquial principal permeable. Atelectasias segmentarias basales posteriores. No se identifican focos de condensación ni nódulos sospechosos. Enfisema paraseptal leve en lóbulos superiores. Derrame pleural leve bilateral, mayor a izquierda, de menor cuantía que en examen previo. No se identifica neumotórax. Corazón de tamaño normal. No se identifica derrame pericárdico. Calcificación en los velos de la válvula aórtica. Grandes vasos mediastínicos de trayecto normal. Catéter venoso central con extremo distal en la unión cavo atrial. Defecto de llenado endoluminal de la vena yugular interna derecha adyacente al sitio inserción del catéter, compatible con trombosis parcial. Catéter central izquierdo con extremo en vena innominada. No se observan linfonodos mediastínicos aumentados de tamaño. No se identifican lesiones óseas traumáticas ni destructivas en el esqueleto torácico. Sonda de alimentación cursando por esófago con extremo distal en cuerpo gástrico.

Impresión:
Derrame pleural bilateral leve, de menor cuantía. Trombosis parcial de la vena yugular interna asociada a catéter. Resto sin variaciones.